Informe de TC de tórax

Hallazgos:
Arbol traqueobronquial principal permeable. En el parénquima pulmonar no observo nódulos, áreas de condensación ni signos de compromiso intersticial. No hay signos de derrame pleural. En el mediastino la aorta y la arteria pulmonar presentan calibre normal. Pericardio fino, sin calcificaciones. Corazón de tamaño normal. Esófago torácico de características normales. Se observa una fractura consolidada del 9° arco anterior derecho.

Impresión:
Sin hallazgos sugerentes de extensión intratorácica de su enfermedad de base.